Descripción de hallazgos: Traquea y bronquios permeables. No se observan focos de condensación ni nódulos sospechosos. Granuloma calcificado en el lóbulo inferior derecho. Grandes vasos del mediastino y corazón sin variaciones. No se observan adenopatías mediastínicas ni hiliares. No se observan lesiones óseas destructivas. Dos nódulos sólidos de hasta 10 mm en región mamaria izquierda, inespecíficos, sin cambios.
Impresión: Examen sin hallazgos sugerentes de diseminación secundaria en el tórax.